INFORME DE TC DE TÓRAX

HALLAZGOS:
Vía aérea principal permeable. Pequeña imagen quística paratraqueal posterior derecha. Múltiples nódulos y masas pulmonares hipervasculares distribuidas en ambos campos, las que presentan mayor tamaño respecto a examen previo. A modo de ejemplo el nódulo del LSI mide 27 mm (media 21mm), la masa del LM mide 83 mm (media 65 mm), un nódulo periférico del LII mide 23 mm (media 20 mm). Superficies pericárdicas sin alteraciones. Corazón de tamaño normal. Grandes vasos mediastínicos de calibre y trayecto normal. El tronco de la arteria de la arteria pulmonar mide 24 mm y la aorta ascendente mide 32 mm. Adenopatías mediastínicas de grupos subaórtico y paratraqueal derecha, de mayor tamaño respecto a examen previo. Esqueleto torácico sin evidencias de lesiones destructivas.

IMPRESIÓN:
Masas y nódulos pulmonares con características de implantes secundarios, de relativo mayor tamaño que en exámenes anteriores. Adenopatías mediastínicas.